TOMOGRAFÍA COMPUTADA DE TÓRAX

HALLAZGOS:
Árbol tráqueo bronquial principal permeable. Se observa tenue patrón de atenuación en mosaico, con áreas de atrapamiento aéreo en espiración. Fibrosis periosteofítica paravertebral con pequeñas bronquiectasias por tracción aisladas. Dos quistes enfisematosos, de paredes fina, de 14 mm en el segmento posterior del lóbulo superior derecho y de 9 mm en el segmento ápico posterior del lóbulo superior izquierdo. Silueta cardiaca de tamaño normal. Grandes vasos mediastínicos de calibre y trayecto normales. Pericardio sin alteraciones. Placa pleural nodular de 3 mm en el aspecto posterior del tercio medio del hemitórax derecho. No se observan linfonodos hiliares ni mediastínicos aumentados de tamaño. Cambios degenerativos en los cuerpos vertebrales dorsales. En el cuerpo vertebral de D5 se observa un foco esclerótico ovalado de 7 mm de aspecto no agresivo que podría corresponder a un foco de enostosis.

IMPRESIÓN:
Signos de obstrucción de la vía aérea pequeña. Quistes enfisematosos pulmonares.